Informe de TC de tórax
Descripción de hallazgos: Tronco de la arteria pulmonar de calibre conservado hasta 28 mm de diámetro transverso. Sus ramas lobares derecha e izquierda se observan permeables, con adecuado contraste hasta sus ramas segmentarias sin imágenes endoluminales sugerentes de trombo. Arco aórtico y vasos supraaórticos de calibre conservado y permeables. Tráquea y bronquios principales de calibre conservado y permeables. Corazón aumentado de tamaño en forma difusa. Ateromatosis cálcica de arterias coronarias. No se observa derrame pericárdico. No se observan adenopatías mediastínicas. Aumento de la densidad en vidrio esmerilado en el segmento anterior del LSI, asociado a engrosamiento septal y retículo intralobulillar. No observo nódulos ni focos de condensación. Engrosamiento pleural basal izquierdo, con presencia de placas calcificadas asociado a atelectasias lineales adyacentes. No se observa derrame pleural ni neumotórax.
Impresión diagnóstica: Examen negativo para tromboembolismo pulmonar actual. Placas pleurales calcificadas basales izquierdas que pudieran corresponder a enfermedad asociada al asbesto. Cardiomegalia. Ateromatosis cálcica aórtica y arterias coronarias. El aumento de densidad del segmento anterior del LSI es inespecífico. Puede corresponder a un foco inflamatorio/infeccioso.